TC de tórax
Hallazgos: Árbol traqueo-bronquial principal permeable. Persiste la tenue opacidad nodular en vidrio esmerilado en el segmento superior del lóbulo inferior izquierdo sin cambios significativos. Se han agregado varios focos en vidrio esmerilado también en el lóbulo inferior izquierdo peribroncovasculares, especialmente en el segmento basal posterior y otras pequeñas opacidades peribronquiolares en el segmento basal medial del lóbulo inferior derecho. Han aparecido opacidades nodulares en los segmentos posterior del lóbulo superior derecho y lateral del lóbulo medio, que determinan leve retracción broncovascular y de las cisuras, la mayor alargada de 32 mm. Se ha resuelto casi completamente la imagen nodular del segmento medial del lóbulo medio. El nódulo observado en el mismo segmento es actualmente más pequeño y alcanza 2 mm (imagen 272) Las imágenes compatibles con secuelas actínicas permanecen sin cambios. Superficies pleurales y pericardio sin alteraciones. Corazón de tamaño normal. Grandes vasos mediastínicos de trayecto y calibre normales. Ateromatosis aortocoronaria. No se observa linfonodos mediastínicos aumentados de tamaño. Esqueleto torácico sin lesiones.
Impresión: Focos de vidrio esmerilado en el lóbulo inferior izquierdo, inespecíficos, pudieran ser de origen inflamatorio. Aparición de opacidades focales en lóbulo medio lóbulo superior derecho, de naturaleza indeterminada. Resolución casi completa de opacidad nodular en lóbulo medio. Resto del examen sin nuevos hallazgos que consignar.